Informe de TC de tórax
Descripción de hallazgos: Arbol traqueobronquial principal permeable. Numerosos nódulos sólidos bilaterales, de distribución al azar, de hasta 7 mm de diámetro. Se asocian a algunos septos interlobulillares engrosados en ambas bases. Adenopatías mediastínicas bilaterales paratraqueales superiores e inferiores, subaórticas, subcarinales, paraesofágicas, retrocrurales, paracardiacas , paravertebrales y de las cadenas mamarias internas, las mayores de 38 y 40 mm. Placas pleurales calcificadas bilaterales sin cambios. Aparicion de engrosamiento pleural nodular basal anterior derecho. Opacidades de aspecto cicatrizal en ambos vértices pulmonares sin cambios significativos. Corazón de tamaño normal con presencia de derrame pericárdico leve y calcificaciones de las arterias coronarias Aorta tóraxica ascendente dilatada, con calcificaciones parietales difusas. No se aprecian lesiones traumáticas o destructivas en la pared toráxica
Impresión: Imágenes compatibles con metástasis pulmonares, linfáticas y pleurales. Derrame pericardico leve Enfermedad pleural relacionada a Asbesto.